Tomografía computada de tórax

Hallazgos:
Árbol tráqueo-bronquial principal permeable. No se observa lesión en los grandes vasos mediastínicos. Calcificaciones en el plano de la válvula aortica. Pulmones hipo insuflados, con bandas atelectasicas en ambos lóbulos inferiores, lingula, lobulo medio y lobulo superior derecho. Foco de condensación comprometiendo fundamentalmente el segmento basal posterior y lateral del lobulo inferior derecho. No se observa imágenes de laceración pulmonar. No se observa neumotórax ni derrame pleural. Corazón de tamaño normal. Fractura del arco anterior de la segunda a la octava costilla derecha. Fractura del arco posterior de la tercera y cuarta costilla derecha. Fractura clavicular derecha.